Tomografía computada de tórax

Antecedentes:
Obstrucción intestinal, sospecha de cáncer de colon, estudio de diseminación.

Descripción de hallazgos:
Vía aérea principal permeable, con algunas secreciones en bronquio fuente izquierdo. Han aparecido focos de condensación que comprometen gran parte de los lóbulos inferiores, especialmente a izquierda, respecto a tomografía de abdomen del 8 de junio de 2017. Enfisema pulmonar paraseptal y centrolobulillar predominantemente del lóbulo superior derecho. Dos pequeños nódulos de 2 mm en el lóbulo superior izquierdo (imágenes 102 y 153). Nódulo subpleural de 3 mm en el lóbulo medio (imagen 194). No se observa derrame pleural significativo. Grandes vasos mediastínicos de calibre conservado. Corazón de tamaño normal. No se observa derrame pericárdico. No se observa adenopatías mediastínicas. En cuerpos vertebrales dorsales y lumbares observa pequeñas imágenes redondeadas hipodensas, la mayor en el cuerpo vertebral de T5.

Impresión:
Focos de condensación bibasales. Pequeños nódulos pulmonares bilaterales de naturaleza indeterminada. Enfisema pulmonar. Imágenes hipodensas en cuerpos vertebrales, inespecíficas.